TC de tórax
Hallazgos: Árbol traqueo-bronquial principal permeable. Focos de relleno alveolar de distribución central en el lóbulo medio, en la língula y en ambos lóbulos inferiores, predominantemente a izquierda, sin identificarse cavitaciones. Tampoco se observan nódulos de carácter sospechoso. Bandas atelectásicas subsegmentarias en ambos lóbulos inferiores, lóbulo medio y língula. Leve enfisema paraseptal y centrolobulillar en los lóbulos superiores, predominantemente a derecha. Superficies pleurales y pericardio sin alteraciones. Corazón de tamaño normal. Grandes vasos mediastínicos de trayecto y calibre normales. Linfonodos mediastínicos aumentado de tamaño, de hasta 11 mm en el eje corto en el grupo sub aórtico. Esqueleto torácico sin lesiones traumáticas ni infiltrativas evidentes.
Impresión: Foco de condensación en el lóbulo medio, língula y ambos lóbulos inferiores. Leve enfisema pulmonar.